TOMOGRAFÍA COMPUTADA DE TÓRAX
HALLAZGOS: El tronco de la arteria pulmonar y sus ramas presentan adecuada opacificación tras la administración de medio de contraste. No se evidencia defectos de llenado endoluminales. El tronco de la arteria pulmonar mide 31 mm de diámetro. La relación ventrículo derecho - izquierdo es menor a 1. Aorta y grandes vasos permeables. Linfonodos mediastínicos de hasta 11 mm de diámetro. Corazón aumentado de tamaño. Derrame pericárdico de leve cuantía. Derrame pleural bilateral mayor a derecha de carácter severo, con densidad de 30 UH a derecha, lo que sugiere componente hemático. Atelectasias pasivas de ambos lóbulos inferiores y lóbulo medio. En los cortes superiores de abdomen se identifica severa cantidad de líquido libre intraabdominal.
IMPRESIÓN: Examen negativo para TEP. Signos de hipertensión pulmonar. Cardiomegalia. Derrame pericárdico de carácter leve. Derrame pleural bilateral de carácter severo que determina atelectasias pasivas de lóbulos inferiores y medio.